TC de tórax

Hallazgos:
Extenso derrame pericárdico que se comunica con una colección líquida en mediastino anterior, esta última en estrecho contacto con esternotomía media. Las paredes de esta colección así como las hojas del pericardio se observan engrosadas y se enriquecen con el medio de contraste. El contenido líquido de esta coleccionen algunas zonas presenta altos coeficientes de atenuación, pudiendo existir un componente hemático asociado. El árbol tráqueo bronquial principal se observa permeable. No se observa foco de condensación. Bandas atelectásicas en las bases pulmonares. Derrame pleural laminar a izquierda. Prótesis valvular aórtica. Electrodo marcapaso en ventrículo derecho.

Impresión diagnóstica:
Colección mediastínica anterior.